Informe de TC de tórax
Descripción de hallazgos: Árbol tráqueo-bronquial principal permeable. No se observan imágenes de condensación ni nódulos. Nódulo en vidrio esmerilado de 8 mm en el segmento anterior de lóbulo superior derecho. Neumotórax laminar anterior a derecha. No se observa derrame pleural Superficies pleural y pericárdica sin alteraciones. Grandes vasos mediastínicos de trayecto y calibre normal, sin evidencias de lesión. Corazón de tamaño normal. No se observa linfonodos mediastínicos aumentados de tamaño. Fractura conminuta de clavícula derecha. Fractura del cuerpo escapular derecho. Fracturas por aplastamiento de los cuerpos vertebrales de T6 y T8, presentes en estudio previo. Rasgo de fractura en plataforma superior de vertebra de T11.
Impresión: Neumotórax laminar derecho.. Fractura conminuta de clavícula derecha. Fractura del cuerpo escapular derecho. Fractura de cuerpo vertebral de T11. Fractura de cuerpos vertebrales de T6 y T8, antiguas. Nodulo en vidrio esmerilado del LSD (se sugiere control anual).